Tomografía computada de tórax

Hallazgos:
En el territorio vascular pulmonar no se observan defectos de llene que sugieran trombos. El tronco de la arteria pulmonar de calibre conservado, mide 29 mm. Corazón de tamaño normal. La relación VD - VI menor de 1. Placas de ateroma en la pared aórtica y arterias coronarias. No se observan adenopatías hiliares o mediastínicas. Pequeña hernia hiatal por deslizamiento. Tráquea y bronquios permeables. Leve dilatación bronquial cilíndrica en segmentos basales posteriores de los lóbulos inferiores. No se definen focos de condensación. Nódulo de 5 mm en el lóbulo superior izquierdo (imagen 147), presente en estudios previos, sin cambios Superficies pleurales normales. Estructura ósea sin lesiones.

Impresión diagnóstica:
Sin evidencia de tromboembolismo pulmonar actual. Bronquiectasias cilíndricas basales posteriores. Aterosclerosis aórtica y coronaria.